Tomografía computada de tórax

Hallazgos:
Árbol tráqueo-bronquial principal permeable. Grandes vasos mediastínicos de trayecto y calibre normal. Calcificaciones aórticas Pulmones bien insuflados. Opacidades reticulares y en vidrio esmerilado de predominio basal periférico, con escasas imágenes de bronquiolectasias por tracción, sin evidencias de panal. Múltiples nódulos calcificados bilaterales de aspecto benigno No se observa derrame pleural. No se observa linfonodos mediastínicos aumentados de tamaño. Corazón de tamaño normal.

Impresión:
Enfermedad pulmonar difusa, con escasos elementos de fibrosis (bronquiolectasias por tracción) y predominio de vidrio esmerilado, sin patrón característico de UIP. Estos hallazgos pueden estar en el contexto de toxicidad pulmonar por metotrexato